INFORME DE TC DE TÓRAX
DESCRIPCIÓN DE HALLAZGOS: Vía aérea principal permeable. Bandas atelectásicas bibasales. No se observa focos de condensación. Opacidad pulmonar focal quística en el segmento anterior del lóbulo superior izquierdo, rodeada de tenue vidrio esmerilado y con leve engrosamiento parietal asimétrico, de 10 mm (imagen 65). No se observó derrame pleural. Grandes vasos mediastínicos permeables y de calibre normal, algunas calcificaciones parietales aórticas. Corazón de tamaño normal. Calcificaciones coronarias. No se observa derrame pericárdico. Tampoco se identificaron adenopatías. Pequeñas imágenes hipodensas difusas en el esqueleto axiales, inespecíficas.
IMPRESIÓN: Opacidad pulmonar focal quística de lóbulo superior izquierdo, de naturaleza indeterminada. Ateromatosis aortocoronaria.